Descripción de hallazgos: Se obtiene adecuada opacificación de la arteria pulmonar y sus ramas. Tronco de la arteria pulmonar aumentado de calibre, dilatado hasta 3.7 cm. En la arteria pulmonar derecha, a nivel de la rama descendente se observa una imagen lineal, que impresiona corresponder a secuela de trombo antiguo recanalizado. Resto de las ramas sin imágenes endoluminales sugerentes de trombos. Árbol traqueo bronquial principal permeable. Parénquima pulmonar con evidencias de una enfermedad pulmonar intersticial difusa caracterizada por “panal de abeja” de predominio basal y periférico subpleural, presencia de bronquiectasias por tracción, con predominio de las regiones inferiores pulmonares. No se observan focos de condensación No se observa derrame pleural. No se observan adenopatías mediastínicas mayores a 10 mm. Corazón de tamaño normal. No se observa derrame pericárdico. Se observan algunas placas de ateroma calcificadas a nivel del cayado aórtico.
Impresión diagnóstica: Secuela de tromboembolismo pulmonar antiguo, sin evidencias de tromboembolismo actual. Aumento de calibre del tronco de la arteria pulmonar compatible con hipertensión pulmonar. Enfermedad pulmonar intersticial difusa con características de UIP.